TC de tórax

Descripción de hallazgos:
Árbol traqueo-bronquial principal permeable. Masa pulmonar central del lóbulo superior izquierdo, con epicentro en su segmento apicoposterior, de realce heterogéneo, con algunas calcificaciones pequeñas, mide aproximadamente 73 x 76 mm en sus diámetros mayores. La masa hacia posterior se encuentra delimitada por la cisura mayor, la que abomba; hacia lateral sin claro contacto con la superficie pleural; y hacia medial compromete el hilio izquierdo rodeando e invadiendo al bronquio principal izquierdo, disminuyendo su calibre en aproximadamente un 50%, y amputando el bronquio y vasos segmentarios del lóbulo superior y del segmento superior de la língula. Además, contacta el arco aórtico observándose un fino plano graso de clivaje y envuelve la arteria pulmonar izquierda. Adyacente a la masa pulmonar se observan múltiples pequeños nódulos satélite y vidrio esmerilado. Engrosamiento septal liso del lóbulo superior izquierdo, de predominio en el segmento apicoposterior. Mínimo enfisema pulmonar paraseptal. Superficies pleurales y pericardio sin alteraciones. Corazón de tamaño normal. Calcificación del plano valvular aórtico. Dilatación de la aorta ascendente, mide 45 mm. Calcificaciones en los velos de la válvula aórtica. No se observan linfonodos mayores de 10 mm. Esqueleto torácico sin lesiones infiltrativas ni traumáticas. Aumento del tamaño tiroideo.

Impresión:
Masa pulmonar central izquierda de aspecto neoplásico, con extensión hiliar según lo descrito. Engrosamiento septal izquierdo que puede corresponder a edema o linfangitis carcinomatosa. Bocio difuso. Dilatación de aorta ascendente. Ateromatosis aórtica.